INFORME DE TC DE TÓRAX

HALLAZGOS:
Árbol traqueo-bronquial principal permeable. Bronquiectasia quística aislada en el segmento apical de lóbulo superior derecho. Múltiples nódulos y masas pulmonares de distribución al azar, en su mayoría cavitados y de bordes espiculados, con tenue halo en vidrio esmerilado. Los de mayor tamaño ubicados en el segmento basal posterior del lóbulo inferior izquierdo de 39 mm (imagen 245) y en el segmento basal posterior del lóbulo inferior derecho de 35 mm (imagen 226). Leve enfisema pulmonar paraseptal en lóbulos superiores. Superficies pleurales y pericardio sin alteraciones. Corazón con aumento de tamaño de la aurícula izquierda. Calcificaciones de los planos valvulares aórtico y mitral de Ateromatosis calcificada aortica y coronaria. Grandes vasos mediastínicos de trayecto y calibre normales. No se observan linfonodos mediastínicos aumentados de tamaño. Esqueleto torácico sin lesiones traumáticas ni infiltrativas evidentes.

IMPRESIÓN DIAGNÓSTICA:
Nódulos y masas pulmonares compatibles con implantes secundarios. Leve enfisema pulmonar. Ateromatosis aortica y coronaria. Cardiomegalia con dilatación de la aurícula izquierda.